Tomografía computada de tórax

Descripción de hallazgos:
Árbol traqueo-bronquial principal permeable. Se identifica un defecto de llene y dilatación vascular, compatible con trombosis aguda de la bifurcación del tronco pulmonar, con compromiso de ramas para el segmento apico posterior del LSI, de la língula y de la interlobar izquierda, regiones que en ventana parenquimatosa muestran condensación periférica que pueden corresponder a focos de hemorragia o infarto pulmonar. También se identifica compromiso de rama para el segmento apical del LSD. El tronco e la arteria pulmonar se observa dilatado, hasta 41 mm. Sin identificar alteración en la relación de cámaras cardiacas, con relación VD/VI < 1. Corazón de tamaño normal. Opacidades en vidrio esmerilado en segmentos posteriores de ambos lóbulos superiores mayor a izquierda y atectasias subsegmentarias bibasales. Nódulo pulmonar de 7 mm en el LSI. Superficies pleurales y pericardio sin alteraciones. No se observa derrame pleural. No se observan linfonodos mediastínicos aumentados de tamaño. Esqueleto torácico sin lesiones traumáticas ni infiltrativas evidentes. Placas de ateroma tenuemente calcificadas en arco aórtico y arterias coronarias. Sonda enteral con extremo en estomago. Catéter venoso central derecho con extremo en vena cava superior.

Impresión diagnóstica:
Signos de tromboembolismo pulmonar agudo. Focos de condensación en el pulmón izquierdo que corresponden a hemorragia o infarto pulmonar. Importante dilatación del tronco de la arteria pulmonar, compatible con hipertensión pulmonar. Nódulo pulmonar izquierdo de naturaleza indeterminada. Ateromatosis cálcica de arco aórtico y coronarias.